TC de tórax
Descripción de hallazgos: Examen técnicamente adecuado, con buena opacificación de la arteria pulmonar y sus ramas. No se observan defectos de llene en el árbol arterial pulmonar compatibles con trombos. Tronco de la arteria pulmonar de 26 mm de diámetro. Cámaras cardíacas aumentadas de tamaño a expensas de cavidades izquierdas, con relación VD/VI < 1. Dispositivo de marcapaso unicameral en hemitórax izquierdo con electrodo posicionado en VD. Stent coronarios y ateromatosis coronaria. Grandes vasos mediastínicos de calibre normal. Placas parietales calcificadas de la aorta, arco aórtico y vasos supraaórticos. Adenopatía paratraqueal derecha de 12 mm de diámetro menor, de aspecto reactivo. Superficies pleurales y pericardio sin alteraciones. Árbol traqueo-bronquial principal permeable. Opacidades en vidrio esmerilado bilaterales que comprometen todos los lóbulos pulmonares de predominio basales, alguna de estas condensantes. Espondilosis cervico - dorsal. Fractura antigua de la décima costilla izquierda. No se observan otras lesiones traumáticas ni de aspecto agresivo.
Impresión: Examen sin evidencias de tromboembolismo pulmonar. Hallazgos sugerentes de neumonía COVID-19. Cardiomegalia a expensas de cavidades izquierdas. Ateromatosis aortocoronaria y de vasos supraaórticos. Fractura antigua de la décima costilla izquierda. Espondilosis cervico-dorsal.